Informe de TC de tórax
Hallazgos: Árbol tráqueo-bronquial principal permeable. Grandes vasos mediastínicos de trayecto y calibre normal. Corazón de tamaño normal. Múltiples pequeños nódulos pulmonares bilaterales, los de mayor tamaño miden 6 mm y se ubican en los segmento basal lateral del LID y anteromedial del LII. No se observa derrame pleural ni neumotorax. Adenopatías mediastinicas, las de mayor tamaño se ubican en espacio subcarinal y prevascular, miden 14 y 11 mm respectivamente. Parénquima tiroideo heterogéneo. Defecto de llene en la vena yugular interna izquierda, que puede corresponder a trombo. Reservorio de quimioterapia en región pectoral derecha con extremo distal del catéter en vena cava superior. Lesiones óseas en cuerpos vertebrales dorsales, de bordes escleróticos, con compromiso cortical, de aspecto secundario.
Impresión: Defecto de llene en vena yugular interna izquierda, que puede corresponder a trombo, se sugiere complementar estudio con Eco- Doppler. Múltiples nódulos pulmonares bilaterales, de aspecto indeterminado. Adenopatías mediastínicas. Lesiones de aspecto secundario en columna dorsal.